Descripción de hallazgos: Vía aérea principal permeable, con algunas secreciones en la tráquea y bronquio fuente izquierdo. Enfisema pulmonar centrolobulillar confluente bilateral. Atelectasia parcial de los lóbulos inferiores. Leve derrame pleural bilateral. No se observa focos de condensación. Nódulo sólido de 4 mm en el segmento lingular superior. No se observa nódulos de morfología sospechosa. Grandes vasos mediastínicos permeables y de calibre conservado. Calcificaciones parietales aórticas y en el origen de los troncos supraaórticos. Glándula tiroides aumentada de tamaño, con nódulos hipodensos bilaterales. Corazón de tamaño normal, calcificaciones coronarias, no se observa derrame pericárdico. Pequeñas adenopatías en cadena mamaria interna derecha de 5 mm. Muy pequeña hernia hiatal por deslizamiento. Enfisema de partes blandas en región pectoral derecha y en el cuadrante superior izquierdo del abdomen. Fractura con signos de consolidación en evolución del cuarto arco costal anterior derecho, casi a nivel de la unión costocondral. No se observa lesiones óseas de carácter infiltrativo.
Impresión diagnóstica: Atelectasias bibasales. Mínimo derrame pleural bilateral. Bocio nodular. Ateromatosis aortocoronaria. Pequeñas adenopatías en cadena mamaria interna derecha, inespecíficas. Enfisema pulmonar. Fractura con signos de consolidación en evolución costal anterior derecha.